TOMOGRAFÍA COMPUTADA DE TÓRAX
DESCRIPCIÓN DE HALLAZGOS: Árbol tráqueo-bronquial principal permeable. Pulmones hipoinsuflados, con focos de condensación bilaterales, sin cambios significativos, asociados a bronquiectasias. Una condensación izquierda se observa cavitada, sin variaciones. Bandas atelectásicas en los lóbulos inferiores. Mínimo derrame pleural a izquierda. Arteria pulmonar a nivel de la bifurcación de calibre aumentado, mide 39 mm. Corazón de tamaño límite superior. Se observa tubo endotraqueal a 3 cm de la carina, apoyado en la pared derecha de la traquea No se observa linfonodos mediastínicos aumentados de tamaño. Catéter venoso yugular derecho, con su extremo inferior en aurícula derecha. Sonda enteral con extremo distal en ángulo de Treitz.
IMPRESIÓN: Focos de condensación pulmonar sin variaciones significativas. Mínimo derrame pleural izquierdo. Aumento de calibre de tronco de la arteria pulmonar, compatible con hipertensión pulmonar